Tomografía computada de tórax

Hallazgos:
Árbol traqueo-bronquial principal permeable. Pulmones sin imágenes de condensación. Estabilidad en los nódulos pulmonares sólidos de 6 mm en el segmento apical del LID (imagen 143) y de 5 mm en el segmento apical del LSD (imagen 50). Pequeño nódulo de 3 mm en el LSI (imagen 63), calcificado, benigno. Mínimo enfisema paraseptal apical. Superficies pleurales y pericardio sin alteraciones. Corazón de tamaño normal. Grandes vasos mediastínicos de trayecto y calibre normales. No se observa linfonodos mediastínicos aumentados de tamaño. Esqueleto torácico sin lesiones traumáticas ni infiltrativas evidentes. Unión esófago-gástrica en posición normal infradiafragmática. Nódulo tiroideo izquierdo hipodenso de 9 mm sin cambios, significativos.

Impresión:
Pequeños nódulos pulmonares derechos inespecíficos, estables. Nódulo tiroideo izquierdo.